TC de tórax
Hallazgos: Corazón aumentado de tamaño. Calcificaciones valvulares mitrales. Aorta permeable de calibre normal. Dilatación de la arteria pulmonar, mide 39 mm a nivel tronco. No se observan adenopatías mediastinicas. Traquea y bronquios principales permeables, tubo de traqueotomía bien situado. Bronquio traqueal derecho. Pulmones hipoinsuflados. Imágenes lineales de aspecto residual en ápice pulmonar derecho. Bandas atelectásicas subsegmentarias en ambos lóbulos inferiores. No se observan focos de condensación. No se observa derrame pleural ni pericardico.
Impresión: Signos de hipertensión pulmonar. Cardiomegalia. Bandas atelectásicas subsegmentarias bibasales.